TC de tórax

ANTECEDENTES: Obs daño alveolar difuso. Obs EPD. Se compara con estudio 21-06-2016. ANTECEDENTES: Artefacto por movimiento respiratorio principalmente en las bases pulmonares. Árbol traqueobronquial principal permeable con aumento de grosor de paredes bronquiales lobares y segmentarias. El vidrio esmerilado difuso bilateral y el compromiso intersticial ante descrito ha disminuido significativamente, persistiendo engrosamiento septal principalmente en los lóbulos superiores. Opacidades reticulares finas de predominio periférico, asociado a bronquiectasias por tracción, se mantienen sin cambios. No se observa panalización. Pequeños focos de relleno alveolar periféricos en língula y el lóbulo inferior derecho. Superficies pleurales y pericardio sin alteraciones. Corazón de tamaño normal. Grandes vasos mediastínicos de trayecto y calibre normales. Ateromatosis aortica y coronaria calcificada . Linfonodos mediastínicos sin cambios significativos, el mayor paratraqueal inferior derecho de 11 mm. Fracturas costales de arcos anteriores a derecha.

Impresión diagnóstica:
Resolución casi completa de los signos de edema pulmonar. Enfermedad pulmonar difusa con fibrosis. Pequeños focos de relleno alveolar izquierdos. Adenopatías mediastínicas sin cambios. Ateromatosis aortocoronaria.